Hallazgos:
Árbol traqueo-bronquial principal permeable. No se observa condensación ni nódulos pulmonares sospechosos. Corazón de tamaño normal. Ateromatosis calcificada coronaria. Grandes vasos mediastínicos de trayecto y calibre normales. Linfonodos del mediastino superior sin cambios significativos, persisten levemente aumentados de tamaño, miden hasta 9 mm. Esqueleto torácico sin lesiones de aspecto infiltrativo ni traumático evidentes. Cambios degenerativos de la columna dorsolumbar. Persiste nódulo tiroideo izquierdo hipodenso. Reservorio de quimioterapia en región pectoral derecha con extremo distal de catéter en vena cava superior.

Impresión:
Examen sin evidencias de diseminación torácica. Nódulo tiroideo.